Hallazgos: Árbol traqueo-bronquial principal permeable. No se observa focos de condensación. Se han resuelto los focos de condensación visualizadas en estudio previo. En la base izquierda se observa una opacidad triangular con retracción de la cisura y bandas parenquimatosas adyacentesque se encuentra en relación con la resolución de un foco infarto este nivel (imagen 221). Atelectasias subsegmetnarias en la língula y segmento basal posterior del LII. No se observa engrosamiento ni derrame pleural. Tampoco hay neumotórax. Corazón de tamaño normal. No se identifica engrosamiento ni derrame pericárdico. Grandes vasos mediastínicos de trayecto y calibre conservados. No se observan defectos de llene en el territorio vascular pulmonar en este control. No se visualizan adenopatías hiliares ni mediastínicas. No se observa lesiones óseas traumáticas ni destructivas en el esqueleto
Impresión: Examen sin hallazgos sugerentes de diseminación en el tórax.